TC de tórax
Descripción de hallazgos: Vía aérea central permeable. No se observa imágenes de condensación. Enfisema paraseptal y centrolobulillar de predominio en los lóbulos superiores. Nódulo pulmonar de 7 mm en el segmento anterior del lóbulo superior derecho. Algunos nódulos pulmonares izquierdos, el mayor de 5 mm subpleural en el segmento superior del lóbulo inferior. Los nódulos descritos ya estaban presentes en estudio de año 2010. No se observa derrame pleural ni neumotórax. Grandes vasos mediastínicos de trayecto y calibre normales. Corazón de tamaño normal. Calcificaciones en arterias coronarias. Linfonodos mediastínicos e hiliares de tamaño normal. Cambios post quirúrgicos en esófago distal.
Impresión: Enfisema pulmonar. Nódulos pulmonares bilaterales, de comportamiento sugerente de naturaleza benigna (estables por 2 años). Ateromatosis cálcica de arterias coronarias.